Informe de TC de tórax

Antecedentes clínicos:
Problemas relacionados con el tabaco.

Descripción de hallazgos:
Árbol traqueo-bronquial principal permeable, algunas secreciones traqueales bajas y engrosamiento parietal bronquial. Algunos focos de impactación mucosa. Bronquiectasias y engrosamiento pleuropulmonar simétrico en los lóbulos superiores, de predominio apical. Leve enfisema centrolobulillar. No se identifica condensaciones. Dos nódulos sólidos de 5 mm en el segmento apical del lóbulo superior derecho (imagen 49 y 47). Micronódulos mal definidos periféricos de los lóbulos superiores, que impresionan corresponder a bronquiolitis respiratoria en relación con hábito tabáquico. Tenues focos de vidrio esmerilado periféricos peribronquiolares algo confluentes en el segmento anterior del lóbulo superior derecho y en la periferia de los lóbulos inferiores, con leve predominio a derecha. No se observa derrame pleural ni pericárdico. Grandes vasos mediastínicos de trayecto y calibre normales, con algunas placas ateromatosas aórticas y de troncos supraaórticos. Corazón de tamaño normal, con algunas calcificaciones coronarias. No se identifica adenopatías mediastínicas ni hiliares. No se observa lesiones destructivas en el esqueleto torácico. Lesión aspecto quístico de lóbulo hepático izquierdo, mide 11 mm.

Impresión:
Leve enfisema pulmonar. Engrosamiento de pleuropulmonar apical bilateral, inespecífico. Tenues focos de vidrio esmerilado periféricos bilaterales, con leve predominio a derecha, que pueden ser de origen inflamatorio. Ateromatosis aórtica.